TC de tórax
Hallazgos: Algunas secreciones en la tráquea. En la base del pulmón derecho se observa leve aumento de atenuación en vidrio esmerilado con tendencia a la distribución peribronquial, y con mayor densidad adyacente a los senos costofrénicos. Se asocia a leve engrosamiento bronquial. No se observan imágenes de condensación o nódulos mayores de 5 mm. Atelectasia de aspecto antiguo-cicatricial en el segmento anterior del lóbulo superior derecho con dilatación bronquial asociada. Atelectasia subsegmentaria basal medial del lóbulo inferior derecho. Superficies pleurales y pericardio sin alteraciones. Corazón de tamaño normal. Aumento de calibre de la aorta ascendente, mide 42 mm. Arteria pulmonar de calibre en el límite de la normalidad. Ateromatosis calcificada aortocoronaria. No se observan linfonodos mediastínicos ni hiliares aumentados de tamaño. No se observan lesiones óseas destructivas o infiltrativas.
Impresión: Aumento de atenuación en vidrio esmerilado en la base hemitórax derecho de aspecto inflamatorio.